INFORME DE TC DE TÓRAX
HALLAZGOS: Árbol traqueo-bronquial principal permeable. Bronquiectasias aisladas en el segmento superior del lóbulo inferior izquierdo. Pulmones sin imágenes de condensación. Pequeño nódulo de 3 mm en el segmento posterior del lóbulo superior derecho (imagen 115), sin cambios. Pequeñas lesiones quísticas residuales, ubicadas en el segmento posterior del lóbulo superior derecho (imagen 137), segmento ápico-posterior del lóbulo superior izquierdo (imagen 100), língula (imagen 135) y segmento basal lateral del lóbulo inferior izquierdo (imagen 217), esta última asociada a un nódulo, sin variaciones significativas respecto a estudio previo. No han aparecido nuevos nódulos pulmonares. Superficies pleurales y pericardio sin alteraciones. Corazón de tamaño normal. Grandes vasos mediastínicos de trayecto y calibre normales. Filtro de vena cava inferior. No se observan linfonodos mediastínicos aumentados de tamaño. No se identifican las lesiones supraclaviculares izquierdas visualizadas en estudios previos ni el nódulo retrocrural derecho, en donde se visualiza actualmente clips quirúrgicos. Esqueleto torácico sin lesiones infiltrativas. Material de osteosíntesis en la clavícula izquierda. Reservorio de quimioterapia en región pectoral izquierda con extremo distal del catéter en la unión cavo-atrial.
IMPRESIÓN DIAGNÓSTICA: Estabilidad del nódulo y las lesiones quísticas pulmonares conocidas. Resolución de las lesiones supraclaviculares izquierdas. Cambios quirúrgicos retrocrurales derechos.